Tomografía computada de tórax
Descripción de hallazgos: El tronco de la arteria pulmonar y sus ramas presentan adecuada opacificación tras la administración de medio de contraste. No se observa defectos de llenado endoluminalres. El tronco de la arteria pulmonar mide 18 mm de diámetro. La relación ventrículo derecho-ventrículo izquierdo es menor a 1. Aorta y sus principales ramas permeables con placas ateromatosas calcificadas aisladas. Corazón de tamaño conservado. No se identifica derrame pericárdico. No se observan linfonodos mediastínicos mayores de 10 mm de diámetro. Pequeños nódulos calcificados de aspecto benigno en ambos pulmones. Imágenes lineales de aspecto residual en el lobulo medio, lingula y segmenta anterior del lobulo superior izquierdo. No se observa derrame pleural. Pequeñas hernias diafragmaticas posteiores bilaterales.
Impresión: Examen negativo para TEP. Nódulos pulmonares calcificados, de aspecto benigno.